Informe de TC de tórax

ANTECEDENTES: Lobectomía superior izquierda. Se cuenta con examen de 6 de enero del presente año para comparar. HALLAZOGS. El árbol traqueo bronquial principal permeable, secuelas de lobectomía superior izquierda. En el parénquima pulmonar persiste un nódulo en vidrio esmerilado en el lóbulo superior derecho, que mide 8 mm y no ha variado significativamente. Finas bandas atelectásicas en el segmento basal anterior del lóbulo inferior izquierdo, sin variaciones significativas. No observo adenopatías mediastínicas. Aorta y arteria pulmonar de calibre normal. Corazón de tamaño normal, no observo derrame pericárdico. Importante aumento de partes blandas en cuadrante superiores de la mama derecha asociado a imagen de clip de demarcación, no evidentes en estudio previo ¿Cambios post biopsia?, correlacionar con antecedentes de procedimientos a este nivel.

Impresión diagnóstica:
Lesión con densidad de partes blandas de la mama derecha, puede corresponder a cambios post procedimiento, correlacionar con antecedentes. No observo cambios significativos respecto a control previo a nivel torácico.